TOMOGRAFÍA COMPUTADA DE TÓRAX
HALLAZGOS: Tráquea y bronquios principales permeables. No se identifican focos de condensación ni nódulos sospechosos, en los segmentos evaluables. Derrame pleural de moderada- extensa cuantía a derecha y moderado a izquierda, sin engrosamiento ni realce de las hojas pleurales, provoca atelectasia de ambos lóbulos inferiores, mayor a derecha. No se observa neumotórax. Corazón de tamaño normal. No se observa derrame pericárdico. Grandes vasos mediastínicos de calibre normal. Ateromatosis calcificada del arco aórtico y aorta descendente. El tronco de la arteria pulmonar mide 27 mm. Adenopatías mediastínicas en todos los grupos e hiliares de hasta 15 mm a nivel paratraqueal inferior derecho, otras retrocrurales, intercostales paracardíacas y mamarias internas. Adenopatías cervicales inferiores y axilares bilaterales de hasta 18 mm y en la pared torácica. No se observan lesiones óseas de aspecto agresivo. Secuela de fractura del sexto y séptimo arco costales derechos. Pequeña lesión hiperdensa que podría corresponder a foco de enostosis en el pedículo derecho de T10. Tiroides aumentada de tamaño, con nódulos bilaterales, el de mayor tamaño a derecha, que se insinúa en el mediastino superior. Lesión redondeada con contenido líquido en las partes blandas laterales de la pared torácica inferior derecha de aproximadamente 25 mm, contacta el plano cutáneo Adenopatías retroperitoneales, lesión focal renal derecha de densidad adiposa de 10 mm y pequeña lesión de aspecto quístico hepática en el segmento IV a. Leve edema periportal.
IMPRESIÓN: Derrame pleural bilateral, mayor a derecha. Adenopatías supra e infradiafragmáticas, pueden estar en contexto de un síndrome linfoproliferativo. Bocio nodular. Ateromatosis aórtica. Angiomiolipoma renal derecho.